TC DE TÓRAX
HALLAZGOS: Examen limitado por radiación dispersa. Árbol tráqueo-bronquial principal permeable. El tronco de la pulmonar está dilatado, mide 41mm Pulmones bien insuflados, sin imágenes de condensación ni nódulos. No se observa derrame pleural. Linfonodos hiliares derechos levemente aumentados de tamaño. Corazón de tamaño normal.
IMPRESIÓN DIAGNÓSTICA: Examen sin evidencias de neumonia. Dilatación del tronco de la arteria pulmonar.